TC de tórax

Hallazgos:
El nódulo pulmonar del segmento apico posterior del lóbulo superior izquierdo ha aumentado de tamaño, actualmente mide 8 mm. y previamente medía 6 mm. En un control anterior del año 2010 medía 3 mm. El nódulo de 3 mm. del segmento anterior no presenta variaciones. No se observan otros nódulos ni focos de condensación. Grandes vasos de configuración y calibre conservado. Ateromatosis aórtica y de arterias coronarias. Corazón de tamaño normal. No se observa linfonodos hiliares o mediastínicos aumentados de tamaño. Pequeño traqueocele derecho. En el lóbulo tiroideo izquierdo se visualiza un nódulo hipodenso de 10 mm. No se observan lesiones óseas.

Impresión:
Aumento de tamaño del nódulo pulmonar del lóbulo superior izquierdo.